TC de tórax
Hallazgos: Árbol tráqueo bronquial principal permeable. Grandes vasos mediastínicos de trayecto y calibre normal. Pulmones adecuadamente insuflados sin imágenes de condensación. Nódulos pulmonares bilaterales de 3 mm sin cambios respecto a examen previo. No se observan linfonodos mediastínicos aumentados de tamaño. No se observa derrame pleural ni neumotórax. Corazón de tamaño normal. No se observa derrame pericárdico. En ventana ósea no se identifican lesiones líticas evidentes.
Impresión diagnóstica: Pequeños nódulos pulmonares bilaterales de naturaleza indeterminada, sin cambios respecto a examen previo.